HALLAZGOS:
Examen técnicamente adecuado, con buena opacificación de la arteria pulmonar y sus ramas. No se observan defectos de llene en el árbol arterial pulmonar compatibles con trombos. Tronco de la arteria pulmonar de 21 mm de diámetro. Cámaras cardiacas de tamaño conservado, con relación VD/VI < 1. Grandes vasos mediastínicos sin alteraciones. No se observan linfonodos mediastínicos mayores de 10 mm. Leve derrame pleural bilateral, más acentuado a derecha. Pericardio sin alteraciones. Árbol traqueo-bronquial principal permeable. Pulmones adecuadamente insuflados. Extensas áreas multifocales de vidrio esmerilado de distribución peribronquial, asociadas a pequeñas lesiones de aspecto quístico y a engrosamiento septal en segmentos basales de lóbulo inferior izquierdo y en ambos lóbulos superiores. Esqueleto torácico sin lesiones traumáticas ni infiltrativas evidentes.

IMPRESIÓN DIAGNÓSTICA:
Examen sin evidencias de tromboembolismo pulmonar. Extensa compromiso parenquimatoso pulmonar según lo descrito, probablemente de origen inflamatorio infeccioso. Considerar germen oportunista. Valorar en contexto clinico y estudiar dirigidamente. Leve derrame pleural bilateral.